Informe de TC de tórax

Descripción de hallazgos:
Nodulos y condensaciones pulmonares multifocales bilaterales periféricas y peribroncovasculares,sin cambios significativos. En ambos lóbulos inferiores se observa discreta disminución de los focos de atenuación en vidrio esmerilado que se apreciaban en control previo. Patrón micronodular perilinfático (compromiso centro lobulillar y subpleural) y septos engrosados en las bases, sin cambios. En el mediastino se observa linfonodos discretamente aumentados de tamaño en situación paratraqueal. En mediastino anterior se observa también algunos linfonodos discretamente aumentados de tamaño y un tejido con densidad de partes blandas que posiblemente corresponde a timo. No se observa derrame pleural. Las estructuras vasculares mediastínicas no presentan alteraciones. Cámaras cardiacas de tamaño dentro de rangos normales.